TC de tórax
Hallazgos: Vía aérea principal permeable. No se observan imágenes de condensación. Opacidades reticulares pulmonares bilaterales de predominio periférico y basal, asociadas a bronquiectasias y bronquiolectasias por tracción. No se observa panalización. Pequeños nódulos pulmonares bilaterales calcificados benignos. No se observa derrame pleural ni neumotórax. Aorta de calibre normal, con placas de ateroma calcificadas parietales. El tronco de la arteria pulmonar mide 40 mm. Corazón con aumento de tamaño de la aurícula izquierda. Calcificaciones en arterias coronarias y en válvula mitral. Linfonodos mediastínicos de hasta 9 mm. Nódulos hipodensos tiroideos bilaterales de hasta 8 mm, algunos calcificados. Cambios quirúrgicos en la mama izquierda.
Impresión diagnóstica: Enfermedad pulmonar difusa con elementos de fibrosis, con patrón de posible UIP. Aumento de tamaño de la aurícula izquierda. Signos de hipertensión pulmonar. Ateromatosis cálcica aórtica y de arterias coronarias.